TC de tórax

Antecedentes:
Tumor frontotemporal insular derecho operado. Obs metástasis. Búsqueda de tumor primario.

Hallazgos:
Tráquea y bronquios permeables. Derrame pleural bilateral leve, con densidad en rango líquido, sin signos de tabicación. Atelectasia en los lóbulos inferiores asociado al derrame. Ascenso del hemidiafragma derecho y atelectasia pasiva en el lóbulo medio. No se observan focos de condensación. Nódulo de 5 mm en el lóbulo inferior izquierdo (imagen 307). Aorta torácica y arteria pulmonar de calibre conservado. Placas de ateroma en la pared aórtica y en arterias coronarias. Corazón de tamaño normal. No se observan adenopatías mediastínicas o hiliares. Sonda enteral avanzada al abdomen. Leve derrame pericárdico. Linfonodos cervicales inferiores y axilares de tamaño normal. Fractura por aplastamiento de T5, sin aumento de partes blandas asociado.

Impresión:
Pequeño nódulo pulmonar izquierdo inespecífico. Derrame pleural bilateral leve. Atelectasia pasiva en ambos lóbulos inferiores y lóbulo medio. Aterosclerosis aórtica.